Descripción de hallazgos:
Arbol tráqueo bronquial principal permeable. No se aprecian focos de condensación ni nódulos sólidos mayores a 3 mm. Superficie pleural y pericárdica sin alteraciones. No hay derrame pleural. Grandes vasos mediastínicos son de tamaño y trayecto conservado. Silueta cardíaca de tamaño normal. Linfonodos mediastínicos menores a 10 mm. Esqueleto óseo sin lesiones líticas.

Impresión:
Examen tomográfico sin hallazgos significativos.